HALLAZGOS:
Árbol traqueo bronquial principal y permeable. Engrosamiento de las paredes bronquiales. Atelectasia subsegmentarias bibasales, mayores a izquierda. Opacidades reticulares y atenuación en vidrio esmerilado de distribución periférica en las bases pulmonares, con zonas de respeto subpleural y escasas bronquiolectasias por tracción. No se observa panal. Pequeño nódulo pulmonar de 7 mm en segmento anterior del lóbulo superior derecho (imagen 60). No se observan imágenes de condensación. Superficies pleurales y pericardio sin alteraciones. Corazón de tamaño normal. Ateromatosis cálcica de aorta, troncos supra-aórticos y coronarias. El resto de los grandes vasos mediastínicos sin alteraciones. No se observa linfonodos aumentados de tamaño. Discreta dilatación del esófago distal

IMPRESIÓN DIAGNÓSTICA:
Enfermedad pulmonar difusa con escasos elementos sugerentes de fibrosis (bronquiolectasias por tracción). Su distribución es sugerente de Neumonia intersticial no especifica (NSIP). Pequeño nódulo pulmonar en lóbulo superior derecho, de aspecto indeterminado. Ateromatosis cálcica aorto - coronaria.